HALLAZGOS:
Traquea permeable. La masa pulmonar central izquierda ha aumentado significativamente de tamaño, mide aproximadamente 12 x 7,6 cm. en el plano axial a nivel de la carina (medía 9,5 x 5,8 cm.). La masa principal ha aumentado su extensión al mediastino medio, rodeando la aorta descendente y el esófago. También ha aumentado su extensión distal en el lóbulo superior, con severa disminución de volumen de éste y retracción de la pared torácica. Además presenta una cavidad en su espesor que se encuentra comunicada con el bronquio fuente izquierdo. En este estudio hay amputación de las ramas arteriales para el pulmón izquierdo, así como de la vena pulmonar superior ipsilateral. Ha aparecido una opacidad nodular de límites mal definidos en la región apical del lóbulo superior izquierdo de aproximadamente 17 mm. Persisten las imágenes cavitadas en el lóbulo inferior izquierdo, sin embargo han disminuido los signos inflamatorios bronquiales y de relleno alveolar de dicho lóbulo significativamente, así como las opacidades en vidrio esmerilado y centro lobulillares del lóbulo superior derecho. Engrosamiento pleural difuso izquierdo. Reservorio con catéter con extremo distal en vena cava superior. El resto del examen no muestra variaciones significativas que consignar.

IMPRESIÓN:
Masa neoplásica central izquierda, de mayor tamaño que en examen previo. Disminución de los signos inflamatorios parenquimatosos del lóbulo superior derecho y lóbulo inferior izquierdo. Resto del estudio sin cambios significativos.